TC de tórax
Antecedentes: Tumor pulmonar, renal cerebral, evaluación oncológica.
Hallazgos: Vía aérea principal permeable, con secreciones en la tráquea y bronquio fuente izquierdo. Discreto engrosamiento de las paredes bronquiales y leve dilatación de bronquios segmentarios en lóbulos inferiores. No se observa focos de condensación. Imagen nodular focal de 11 mm en el segmento anterior del lóbulo superior derecho (imagen 117). Pequeño nódulo de 3 mm en el segmento medial del lóbulo medio (imagen 158). Nódulos calcificados en el lóbulo superior derecho, benignos. Leve enfisema pulmonar de predominio paraseptal. No se observa derrame pleural. Grandes vasos mediastínicos permeables. Extensas placas de ateroma de predominio hipodenso aórticas, especialmente en la aorta descendente supradiafragmática, que además se encuentra dilatada hasta 46 mm. La raíz aórtica también está dilatada hasta 45 mm. Leve dilatación de arterias bronquiales desde el arco aórtico distal. Corazón de tamaño normal, no se observa derrame pericárdico. Linfonodo hiliar derecho aumentado de tamaño hasta 25 mm. No se observa adenopatías mediastínicas. Esqueleto torácico sin lesiones destructivas.
Impresión: Adenopatía hiliar derecha. Nódulos pulmonares derechos de naturaleza indeterminada. Leve enfisema pulmonar. Aneurisma de aorta descendente, dilatación de raíz aórtica y ateromatosis aórtica.